Tomografía computada de tórax

Hallazgos:
Traquea y bronquios permeables y de calibre normal. Bandas atelectásicas basales bilaterales. En el segmento lateral del lóbulo inferior izquierdo se observan dos pequeños nódulos de 4 mm. No se observan focos de consolidación pulmonar. Grandes vasos de configuración normal. La aorta ascendente mide 29 mm y la aorta descendente 21 mm. La arteria pulmonar principal mide 22 mm. Corazón de tamaño normal. Linfonodos hiliares y mediastínicos normales. Calcificaciones parietales en la aorta y arterias coronarias. Derrame pleural izquierdo leve.

Impresión diagnóstica:
· Sin hallazgos sugerentes de enfermedad linfoproliferativa. · Nódulos en el lóbulo inferior izquierdo de naturaleza indeterminada. · Derrame pleural izquierdo leve. · Arteriosclerosis aórtica y de arterias coronarias.